INFORME DE TC DE TÓRAX

HALLAZGOS:
Tráquea y bronquios fuentes permeables. Secreciones en el lumen del bronquio fuente derecho y ocupación completa por contenido hipodenso del bronquio para el lóbulo inferior derecho, que se extiende a bronquios segmentarios. Extenso vidrio esmerilado y foco de relleno alveolar periférico en el lóbulo inferior derecho. Ha disminuido el vidrio esmerilado del lóbulo medio, persisten algunas imágenes lineales e irregulares en el segmento lateral. Pequeñas opacidades de relleno alveolar en la periferia del lóbulo superior derecho. Mínimo enfisema centrolobulillar y paraseptal. Derrame pleural laminar derecho. Corazón aumentado de tamaño. Prótesis valvular aórtica - raíz aórtica. No se observa derrame pericárdico. Dilatación de aorta ascendente distal y de aorta descendente alcanzando un diámetro de 7 cm. En este estudio no contrastado se identifica un flap de disección en el arco aórtico distal, que se extiende hacia caudal. Dilatación sacular del arco aórtico. Calcificaciones parietales aórticas y coronarias. Linfonodos mediastínicos sin cambios. Esqueleto torácico sin lesiones infiltrativas. Alambres de esternotomía continuos. Colelitiasis.

IMPRESIÓN:
Foco de condensación y vidrio esmerilado en el lóbulo inferior derecho, que puede corresponder a hemorragia alveolar. Obstrucción del bronquio lobar inferior derecho. Focos de aspecto inflamatorio en lóbulo medio y lóbulo superior derecho. Dilatación aórtica y signos de disección aórtica tipo B. Ateromatosis aortocoronaria. Colelitiasis.